Hallazgos: Árbol traqueo-bronquial principal permeable. No se observa imágenes de condensación. Bandas atelectásicas en segmento medial de LM de aspecto cicatricial, sin cambios. Dos nódulos pulmonares sólidos de 5 mm en el lóbulo inferior izquierdo (imagen 196) y en el segmento medial del lóbulo medio (imagen 139), sin variaciones de tamaño con estudio previo. Otro nódulo de 3 mm (Imagen 161) en el segmento basal lateral del lóbulo inferior derecho, visto en estudio previo. No se observa nuevos nódulos pulmonares. Pequeño quiste enfisematoso en lóbulo inferior derecho, inespecífico. Superficie pleural y pericardio sin alteraciones. Corazón de tamaño normal. Grandes vasos mediastínicos de trayecto y calibre normales. No se observa linfonodos mediastínicos ni hiliares aumentados de tamaño. Esqueleto torácico sin lesiones traumáticas ni infiltrativas evidentes.
Impresión: Control nódulos pulmonares bilaterales, estables.